Informe de TC de tórax

Hallazgos:
Traquea y bronquios principales permeables. En el segmento medial del lóbulo medio se observa una condensación asociado a bronquiectasias. No se observan otros bronquios dilatados, sólo algunos de paredes irregulares en situación central. Se observa un nódulo de 3 mm. en el segmento anterior del lóbulo superior derecho y un nódulo calcificado en el segmento anterior del lóbulo inferior derecho. Enfisema pulmonar de predominio centrolobulillar visible en las regiones superiores. Grandes vasos permeables y de calibre normal. Leve ateromatosis cálcica a nivel del tronco braquiocefálico derecho y arco aórtico. Linfonodo mediastínico paratraqueal aumentado de tamaño, mide 10 mm de diámetro menor, posiblemente reactivo. Corazón de tamaño normal.

Impresión diagnóstica:
Enfisema pulmonar. Condensación del segmento medial del lóbulo medio asociada a bronquiectasias. Dada la persistencia de esta condensación puede existir cierto grado de organización. Se sugiere controlar. Nódulo de 3 mm. en el segmento anterior del lóbulo superior derecho de aspecto indeterminado